Tomografía computada de tórax
Hallazgos: Se obtiene adecuada representación de la arteria pulmonar, ramas principales, lobares y segmentarias no observando defecto de llene sugerente de tromboembolismo. La arteria pulmonar es de calibre normal. Adecuada expansión de ambos campos pulmonares. El parénquima pulmonar es de densidad conservada no observando focos de condensación, masas ni nódulos evidentes. No se observa derrame pleural ni neumotórax. Arbol traqueobronquial principal permeable y de calibre conservado. Aorta torácica de calibre y trayecto conservado. No se observan adenopatías mediastínicas. Cámaras cardiacas de tamaño dentro de límites normales.
Impresión: Examen sin evidencias de tromboembolismo pulmonar.